TC de tórax
Hallazgos: Vía aérea principal permeable. No se observa imágenes de condensación. Pequeñas opacidades nodulares focales con algunas dilataciones bronquiolares y finas calcificaciones en la periferia del lóbulo inferior derecho, de aspecto residual. No se observa derrame pleural. Grandes vasos mediastínicos de calibre normal, permeables. Corazón de tamaño normal. Linfonodos mediastínicos e hiliares de tamaño normal. Destrucción del cuerpo vertebral T12 por una masa de partes blandas, que se extiende a los elementos posteriores que protruye hacia posterior comprometiendo el diámetro del canal raquídeo en más de un 50%.
Impresión diagnóstica: Lesión lítica de T12 asociado a masa de partes blandas con compromiso del canal raquídeo.